Informe de TC de tórax
Hallazgos: Árbol tráqueo-bronquial principal permeable. No se observa focos de condensación. Escasas opacidades reticulares en la periferia de la base pulmonar derecha hacía anterior. Banda atelectásica basal izquierda. Nódulo en vidrio esmerilado puro de 5 mm en el segmento anterior del LSI (imagen 99). No se observa nódulos pulmonares sólidos ni cavitarios. Superficies pleurales sin alteraciones. Leve derrame pericárdico. Corazón de tamaño normal. Grandes vasos mediastínicos de trayecto y calibre normales. No se observa linfonodos mediastínicos de tamaño aumentado. Esqueleto torácico sin lesiones destructivas. Las imágenes del abdomen superior muestran esplenomegalia severa.
Impresión diagnóstica: Escasas opacidades intersticiales localizadas a derecha, posiblemente residuales. Pequeña atelectasia basal izquierda. Nódulo sub-sólido pulmonar izquierdo de naturaleza indeterminada. Severa esplenomegalia.